Hallazgos: Vía aérea principal permeable. Moderado a extenso neumotórax derecho, leve desviación de las estructuras de línea media hacia la izquierda. Atelectasia parcial del lóbulo inferior derecho y atelectasias en banda en el lóbulo superior derecho y lóbulo inferior izquierdo. Grandes vasos mediastínicos de calibre conservado. Calcificaciones parietales aórticas. Corazón de tamaño normal. No se observa derrame pericárdico. Extensas calcificaciones en arterias coronarias. Cambios quirúrgicos de revascularización miocárdica. Leve a moderado neumomediastino, con neumopericardio. Catéter yugular derecho con extremo distal en vena cava superior. No se observaron adenopatías. Drenajes subxifoideos mediastínicos. Enfisema de partes blandas cervical inferior y preesternal. Alambres de esternotomía bien alineados, la esternotomía presenta una diástasis de 2 mm en manubrio y cuerpo proximal, no se observa colecciones mediastínicas ni signos de osteólisis. Electrodos epicárdicos. Nódulo hipodenso cortical renal derecho que puede corresponder a quiste.
Impresión: Moderado a extenso neumotórax derecho. Atelectasias bilaterales. Neumomediastino y enfisema de partes blandas torácico, en contexto postquirúrgico. Ateromatosis aortocoronaria.